TOMOGRAFÍA COMPUTADA DE TÓRAX

DESCRIPCIÓN DE HALLAZGOS:
Vía aérea tráqueo bronquial principal permeable. Pequeñas bandas atelectásicas basales izquierdas. No se observa linfangitis carcinomatosa. Superficies pleurales y pericardio sin alteraciones. Corazón de tamaño normal. Grandes vasos mediastínicos de calibre y trayecto conservados. El tronco de la arteria pulmonar mide 29 mm sin defectos de llene sugerentes de trombos en sus ramas arteriales. La aorta ascendente mide 29 mm. y la descendente 27 mm .de diámetro, con algunas placas ateromatosas calcificadas en su pared. Los troncos arteriales supraaórticos presentan diámetro normal. No se observa linfonodos mediastínicos aumentados de tamaño. Acentuación de la cifosis dorsal asociado a cambios degenerativos de la columna a este nivel. En cortes abdominales se observa una lesión hipodensa en el segmento VIII del hígado heterogénea con bordes poco definidos y con periferia algo captante, lesión compatible con diagnóstico de referencia.

IMPRESIÓN:
Ateromatosis aórtica.